TC de tórax
Descripción de hallazgos: Arteria pulmonar y sus ramas lobares y segmentarias permeables, de calibre y trayecto conservados, sin imágenes intraluminales sugerentes de trombos. Aorta de trayecto y calibre normales Cavidades cardíacas de tamaño normal No observo linfonodos mediastinicos aumentados de tamaño. Tráquea y bronquios principales permeables. Parénquima pulmonar de adecuada transparencia No se observan condensaciones
Impresión diagnóstica: Exámen sin signos actuales de TEP hasta ramas segmentarias.